Hallazgos:
Árbol traqueobronquial principal permeable. Múltiples opacidades en vidrio esmerilado y algunos focos de condensación de distribución periférica y de morfología redondeada que comprometen todos los lóbulos pulmonares, de predominio en lóbulos inferiores. Atelectasias subsegmentarias bibasales. Superficie pleural y pericardio sin alteraciones. Corazón de tamaño normal. Grandes vasos mediastínicos de trayecto y calibre normal. No se identifican linfonodos mediastínicos mayores de 10 mm. No se observan lesiones óseas de aspecto agresivo. En los segmentos visibles del abdomen se identifican nefrolitiasis bilaterales no obstructivas, la mayor de ellas de 10 mm y 1180 UH a izquierda.

Impresión:
Neumonía multifocal con patrón sugerente COVID-19. Nefrolitiasis bilaterales no obstructivas.